Tomografía computada de tórax

Hallazgos:
Importante dilatación de la arteria pulmonar, con un diámetro de 5 cm en el tronco, 3,7 cm en la arteria pulmonar derecha y 3,5 cm en la izquierda. En el segmento sub apical del lóbulo superior derecho se observa un trombo excéntrico, que disminuye moderadamente el calibre vascular. En el resto del territorio pulmonar no se observan trombos. Corazón aumentado de tamaño a expensas principalmente de las cavidades derechas, especialmente la aurícula. Parece existir una comunicación entre la aurícula derecha y la aurícula izquierda. Moderado derrame pericárdico. La relación ventrículo derecho - ventrículo izquierdo es mayor de 1. El parénquima pulmonar se observa perfusión en mosaico. Disminución de volumen y opacidades atelectásicas basales bilaterales. No se observa derrame pleural. Linfonodos hiliares y mediastínicos de tamaño conservado. Ateromatosis aórtica.

Impresión:
Comunicación interauricular. Hallazgos compatibles con hipertensión pulmonar severa. Moderado derrame pericárdico. Pequeño trombo de aspecto crónico en el segmento apical del lóbulo superior derecho. Bandas atelectásicas basales bilaterales. Ateromatosis aórtica.